INFORME DE TC DE TÓRAX

DESCRIPCIÓN DE HALLAZGOS:
Arteria pulmonar de calibre normal, ramas principales intrapulmonares permeables, no se evidencia tromboembolismo central. Vía aérea central permeable, tubo traqueal bien posicionado. Pulmones poco insuflados, presentando atelectasia pasiva compresiva los segmentos basales de ambos lóbulos inferiores, con algunos tapones mucosos. Leve enfisema pulmonar. Derrame pleural bilateral de moderada cuantía, sin realce de hojas pleurales ni signos de encapsulamiento. Corazón aumentado tamaño con crecimiento de cavidades izquierdas. No observo dilatación del VD. Derrame pericárdico laminar. Mínima calcificación de troncos supraaórticos. No hay linfoadenopatías mediastínicas. Tiroides de aspecto nodular. Vía venosa central yugular derecha presentando un trombo adosado en su segmento cervical, no oclusivo. Resto sin cambios.

IMPRESIÓN DIAGNÓSTICA:
Moderado derrame pleural bilateral asociado a atelectasia pasiva de lóbulos inferiores. Cardiomegalia, dilatación de VI. No se demostró tromboembolismo pulmonar. Trombosis no oclusiva en torno a catéter yugular derecho.